INFORME DE TC DE TÓRAX
ANTECEDENTES: Tumor vesical. No se cuenta con tomografías previas.
DESCRIPCIÓN DE HALLAZGOS: Examen limitado por artefacto de movimiento respiratorio. Vía aérea principal permeable. No se observa focos de condensación ni nódulos mayores de 5 mm. No se observa derrame pleural. Superficie pleural lisa. Grandes vasos mediastínicos permeables y de calibre conservado. Troncos supraaórticos elongados. Corazón de tamaño normal. Calcificaciones coronarias. No se observa derrame pericárdico. No se identifica adenopatías mediastínicas. Glándula tiroides aumentada de tamaño en forma difusa, heterogénea, con pequeñas calcificaciones. Esqueleto torácico sin lesiones infiltrativas. Acentuados cambios degenerativos en columna dorsal inferior.
IMPRESIÓN: Sin evidencias de diseminación secundaria. Bocio. Ateromatosis coronaria.